Informe de TC de tórax

Hallazgos:
Arbol tráqueo bronquial principal permeable. Vena cava izquierda persistente desembocando en el seno coronario. Aorta ascendente elongada y discretamente dilatada. Se sobre proyecta a las estructuras del hilio derecho lo que probablemente da cuenta de la mayor densidad de este último en la radiografía de tórax simple. No se observa masas u otras alteraciones a nivel del hilio pulmonar derecho. No se observa linfonodos mediastínicos aumentados de tamaño. Cámaras cardíacas de tamaño dentro de rangos normales. Imágenes aisladas de enfisema centro - lobulillar. Nódulo de 3 mm. de diámetro en el segmento medial del lóbulo medio. Nódulo de 6 mm. de diámetro para-cisural en el segmento superior del lóbulo inferior izquierdo. Finas bandas atelectásicas en língula y lóbulos inferiores. Nodulos hipodensos en el hígado, el mayor de ellos de 5.6 cm. de diámetro, compatibles con quistes.